Informe de TC de tórax

Hallazgos:
Árbol traqueo-bronquial principal permeable. Bandas atelectásicas subsegmentarias en lóbulos inferiores. Nódulo paracisural de 5 mm en el segmento lateral del lóbulo medio. Nódulo subpleural calcificado de 7 mm en el segmento basal posterior del LII. Placas pleurales calcificadas bilaterales. Derrame pleural laminar derecho. Corazón de tamaño normal. No se observa derrame pericárdico. Grandes vasos mediastínicos de trayecto y calibre normales. Leve ateromatosis cálcica aórtica. Catéter venoso central yugular derecho con su extremo en vena cava superior. Adenopatías paratraqueales inferiores derechas de hasta 12 mm, una de ellas calcificada. Nódulo tiroideo derecho de 32 mm. Esqueleto torácico sin lesiones.

Impresión diagnóstica:
Nódulo pulmonar derecho de naturaleza indeterminada. Placas pleurales calcificadas bilaterales, asociadas a derrame pleural laminar derecho. Considerar dentro de los diagnósticos diferenciales enfermedad pleural relacionada al asbesto. Nódulo tiroideo.